Tomografía computada de tórax
Hallazgos: Árbol traqueo-bronquial principal permeable. Pequeños traqueoceles. Persiste leve disminución de calibre de la tráquea subglótica, con un diámetro mínimo transversal de 8,4 mm. El nódulo subsólido de 3 mm en el segmento apical del LSD (imagen 62), actualmente es sólido y bien delimitado. El nódulo sólido de 4 mm en el segmento anterior del LSI no ha variado (imagen 100). Nódulo sólido de 5 mm apical derecho, sin cambios (imagen 47), con leve retracción pleuroparenquimatosa. No se observa imágenes de condensación. No se observa derrame pleural. Mínimo engrosamiento pleural en cisuras mayores, de aspecto residual. Corazón de tamaño normal. No se observa derrame pericárdico. Grandes vasos mediastínicos de trayecto y calibre normales. Ateromatosis aortocoronaria. Linfonodo de 11 mm subcarinal, sin cambios respecto al previo. Marcados cambios degenerativos de la columna dorsal. No se observa lesiones óseas destructivas. Secuelas de fractura de arcos costales anteriores izquierdos. Cambios postquirúrgicos de gastrectomía. Nódulo hipodenso de 57 mm en el riñón izquierdo.
Impresión diagnóstica: Pequeño nódulo sólido del lóbulo superior derecho, previamente subsólido. Resto de nódulos sin cambios. Ateromatosis aortocoronaria.